HALLAZGOS:
Vía aérea principal permeable. Foco de condensación cavitado que compromete el segmento superior del lóbulo inferior izquierdo, de pared lobulada, que alcanza un espesor de hasta 7 mm. Además se observa focos de relleno alveolar mal delimitados que comprometen los segmentos basales del lóbulo inferior izquierdo, especialmente el basal anteromedial y la región central de la língula. Periférico a los focos de relleno alveolar se observa algunas densidades nodulares centrolobulillares. También hay nódulos centrolobulillares con distribución en "árbol en brote" en el segmento anterior del lóbulo superior derecho y, en menor medida, en el segmento lateral del lóbulo medio. Nódulos de 4 mm en el lóbulo superior izquierdo (imágenes 67 y 121). No se observa derrame pleural. Aumento de calibre del tronco arterial pulmonar, mide 33 mm. Corazón de tamaño conservado. Calcificaciones en arterias coronarias. No se observa derrame pericárdico. Algunos linfonodos mediastínicos, no mayores de 10 mm. Esqueleto torácico sin lesiones destructivas. Aumento difuso de tamaño de la glándula tiroides.

IMPRESIÓN:
Neumonía multifocal izquierda cavitada, según lo descrito y signos de bronquiolitis infecciosa del lóbulo superior derecho. Dentro de los diagnósticos diferenciales, considerar etiología TBC. Pequeños nódulos pulmonares izquierdos de naturaleza indeterminada. Dilatación del tronco arterial pulmonar. Ateromatosis coronaria. Bocio.